Informe de TC de tórax

Descripción de hallazgos:
Tráquea y bronquios principales permeables. Pulmones adecuadamente insuflados, sin imágenes de condensación ni nódulos sospechosos. Imagen cistoidea en segmento posterior del lóbulo superior derecho, sin cambios. No se observa linfonodos medistínicos mayores de 10 mm. No se observa derrame pleural. Pericardio sin alteraciones. Corazón de tamaño normal. Grandes vasos mediastínicos de trayecto y calibre normales. Dilatación sacular con calcificaciones parietales entre el arco aórtico y aorta descendente proximal, ya descrita en exámenes previos, sin cambios. Reservorio en región pectoral derecha con catéter con extremo distal en aurícula derecha. Esqueleto torácico sin lesiones infiltrativas.. Espondilosis dorsal leve.

Impresión diagnóstica:
Examen sin evidencia de diseminación intratorácica, sin cambios.